Antecedentes clínicos: Cáncer de colon etapa IV en tratamiento paliativo. Se compara con examen de noviembre de 2019.
Descripción de hallazgos: Vía aérea principal permeable. No se observa condensaciones. La mayoría de los nódulos pulmonares que se controla han disminuido de tamaño, como ejemplo, un nódulo sólido del segmento apical del lóbulo superior derecho ha disminuido de 15 a 9 mm, un nódulo central peribroncovascular en el lóbulo inferior izquierdo ha disminuido de 17 a 13 mm y otro peribroncovascular del segmento anterior del LSD ha disminuido de 16 a 11 mm. Ya no es visible el foco de vidrio esmerilado del lóbulo inferior izquierdo, descrito previamente. No se observa derrame pleural. Tiroides con nódulos bilaterales, el mayor sólido quístico a derecha. Grandes vasos mediastínicos permeables, con placas de ateroma parcialmente calcificadas parietales aórticas y en troncos supraaórticos. El tronco de la arteria pulmonar mide 31 mm. Corazón de tamaño normal. Calcificación del anillo mitral. No se observa derrame pericárdico. No se observaron adenopatías. Reservorio subcutáneo en pared torácica anterior derecha, con extremo de catéter en aurícula derecha. Sin lesiones óseas de carácter agresivo. No hay cambios en las adenopatías cervicales inferiores izquierdas ni en la lesión expansiva costal derecha.
Impresión: Significativa disminución de tamaño de los nódulos pulmonares que se controlan. Resto del estudio sin variaciones significativas.